Hallazgos:
Árbol tráqueo-bronquial principal permeable. No se observa imágenes de condensación. Enfisema paraseptal en los lóbulos superiores. No se observa derrame pleural ni neumotórax. Grandes vasos mediastínicos de calibre y trayecto habitual. Corazón de tamaño normal. No se observa derrame pericárdico. Linfonodos mediastínicos de tamaño normal.

Impresión:
Enfisema pulmonar.